TC de tórax

Hallazgos:
Árbol traqueo-bronquial principal permeable. Secreción traqueal y en bronquios fuentes. Parénquima pulmonar sin imágenes de condensación. No han aparecido nódulos sospechosos. Superficie pleural y pericardio sin alteraciones. Corazón de tamaño conservado. Calcificaciones en arterias coronarias. Grandes vasos mediastínicos de trayecto conservado. Placas de ateroma de predominio hipodenso parietales aórticas, de superficie irregular en la aorta descendente. Leve dilatación de aorta descendente proximal, mide 34 mm. No se identifica linfonodos mediastínicos aumentado de tamaño. No se observa lesiones óseas traumáticas ni destructivas. Secuelas de fracturas costales derechas. Nódulo tiroideo izquierdo hipodenso izquierdo de 16 mm.

Impresión diagnóstica:
Ateromatosis aortocoronaria. Leve dilatación de aorta descendente.